TC DE TÓRAX

HALLAZGOS:
Se explora dirigidamente el territorio de arteria pulmonar, sin identificarse defectos tromboembólicos. Tráquea y bronquios de calibre normal, permeables. Bronquiectasias varicosas en segmento ápico posterior de lóbulo superior izquierdo. Atelectasia cicatricial del LII, con numerosas bronquiectasias quisticas y varicosas , particularmente en el segmento superior. Hiperinsuflación compensatoria pulmonar derecha. Granulomas aislados de 3 mm en lóbulos superiores y lóbulo inferior izquierdo. No hay evidencias de derrame pleural. Corazón de tamaño normal. Arteria pulmonar de calibre normal. Aorta de calibre y trayecto normales. Arterias bronquiales izquierdas levemente dilatadas, con origen en cara anterolateral derecha de aorta descendente proximal. No se identifican adenopatías mediastínicas ni axilares. Esófago sin lesiones. Hemangioma en cuerpo vertebral de C7.

IMPRESIÓN:
Atelectasia cicatricial del LII, con numerosas bronquiectasias. Bronquiectasias en segmento apico posterior del lóbulo superior . Leve dilatación de arteria bronquial izquierda.